Hallazgos:
Árbol traqueo-bronquial principal permeable. Pulmones adecuadamente insuflados, sin imágenes de condensación. Pequeños nódulos pulmonares menores a 3 mm en el segmento posterior del lóbulo inferior derecho (imagen 80) y en el segmento superior del lóbulo inferior izquierdo (imagen 121), sin cambios significativos. No han aparecido otros nódulos. Superficies pleurales y pericardio sin alteraciones. Corazón de tamaño normal. Grandes vasos mediastínicos de calibre normal. No se observan linfonodos mediastínicos ni axilares aumentados de tamaño. Esqueleto torácico sin lesiones traumáticas ni infiltrativas evidentes.

Impresión:
Pequeños nódulos pulmonares bilaterales sin cambios. No han aparecido nuevos nódulos.